INFORME DE TC DE TÓRAX
ANTECEDENTES: Tabaquismo crónico.
HALLAZGOS: Tráquea y bronquios permeables. Moderado enfisema pulmonar de predominio centrolobulillar. No se observan focos de condensación ni nódulos mayores de 4 mm. Aorta torácica y arteria pulmonar de calibre conservado. Calcificaciones en relación con la válvula aórtica. Corazón de tamaño normal. Linfonodos hiliares y mediastínicos sin alteraciones. Estructura ósea sin lesiones destructivas o infiltrativas.
IMPRESIÓN: Moderado enfisema pulmonar. Valvulopatía aórtica.